Tomografía computada de tórax

Hallazgos:
Se ha retirado la vía venosa central derecha y central izquierda que tiene su extremo distal a nivel del lumen del tronco venoso izquierdo. El hematoma paratraqueal derecho con algunas burbujas de gas permanece de similar tamaño, presentando un diámetro transverso de 29 mm, antero-posterior de 36 mm sin signos de sangramiento activo, persiste también la leve desviación de la traquea a izquierda. Existe una colección extraluminal anfractuosa del medio de contraste, la cual aparentemente comunica la arteria subclavia derecha a la vena yugular interna derecha proximal, esta estructura mide aproximadamente 15 mm, no observo otras anomalías vasculares. Arteria pulmonar de calibre normal, permeable en sus segmentos proximales. Aorta descendente de calibre normal. Corazón de tamaño conservado. Traquea y vía aérea central de calibre normal, permeable. Condensación atelectásica de segmentos basales de ambos lóbulos inferiores. Pequeño foco nodular de consolidación peribronquial en el segmento anterior del lóbulo superior izquierdo. No observo neumotórax.

Impresión diagnóstica:
Imagen vascular anfractuosa, aparentemente comunicando la arteria subclavia derecha a la vena yugular ipsilateral, con aspecto de una fístula arterio-venosa. Hematoma mediastínico paratraqueal derecho de tamaño estable respecto a estudio previo del día 11 de junio, presenta algunas burbujas de gas en su interior, no se observan signos de sangrado activo. Condensación atelectásica de lóbulos inferiores y leve derrame pleural, no evidentes en estudio previo.